INFORME DE TC DE TÓRAX

DESCRIPCIÓN DE HALLAZGOS:
El examen muestra un derrame pericárdico severo, de distribución relativamente uniforme, aunque predominando en relación a la cara inferior y laterales del corazón. En el espesor del derrame alcanza hasta 40 mm, no se identifica realce significativo ni nódulos en las hojas pericárdicas. Corazón de tamaño normal, calcificación leve de la válvula aórtica, y arterias coronarias. La arteria pulmonar mide 25 mm, ramas permeables en segmento proximales. Aorta torácica de calibre normal, calcificación leve del arco. Presencia de adenopatías paratraqueales, en compartimento supra aórtico, y subcarinal, donde alcanza los 15 mm, no confluentes. Nódulos extrapleurales en la vertiente postero medial del hemitórax derecho, paravertebrales, de 9 mm (2), probablemente adenopatías. Tráquea y bronquios principales permeables, pulmones parcialmente insuflados, opacidades mal delimitadas en vidrio esmerilado en vértice derecho y parcheadas en ambos campos. Engrosamiento leve de los septos interlobulillares, difuso. No hay derrame pleural.

IMPRESIÓN:
Derrame pericárdico severo. Adenopatías mediastínicas, inclusive para vertebrales, plantean cuadro linfoproliferativo. Opacidades pulmonares de aspecto inflamatorio - infeccioso de predominio en lóbulo superior derecho, signos de edema pulmonar intersticial. Ateromatosis aortocoronaria.